Hallazgos:
Aorta torácica de calibre y trayecto conservados en todos sus segmentos. Moderada ateromatosis cálcica de arterias coronarias. Ateromatosis cálcica en la raíz aórtica, arco aórtico, aorta descendente y vasos supraaórticos. No se observan placas de ateroma de la aorta ascendente, tampoco hay placas ulceradas ni móviles en el trayecto torácico de la aorta.. Medidas de la aorta: Segmento Medida (mm) Anillo valvular aórtico 26 Porción sinusal 33 Unión sino-tubular 26 Aorta ascendente proximal 28 Aorta ascendente distal 28 Arco aórtico transverso 28 Arco aórtico distal 27 Istmo 25 Aorta descendente 25 Aorta infradiafragmática 26 Aorta a la altura del tronco celíaco 26 Aorta a la altura de la arteria mesentérica superior 23 Aorta a la altura de las arterias renales 22 Aorta infrarrenal 18 Origen convencional de troncos supraaórticos, que presentan algunas placas calicilares, sin estenosis. Arterias subclavias de calibre normal. Tronco de la arteria pulmonar de 24 mm de diámetro. Corazón de tamaño normal. No se observa linfonodos mediastínicos aumentados de tamaño. Superficies pleurales y pericardio sin alteraciones. Árbol traqueo-bronquial principal permeable. Pulmones adecuadamente insuflados, sin imágenes de condensación ni nódulos sospechosos. Escaso enfisema paraseptal en lóbulos superiores. Persiste tenue opacidad mal delimitada en vidrio esmerilado del lóbulo superior derecho de aspecto inflamatorio. Esqueleto torácico sin lesiones traumáticas ni destructivas.

Impresión:
Ateromatosis aorto-coronaria y de vasos supraaórticos. Escaso enfisema pulmonar.